HALLAZGOS:
Árbol traqueo-bronquial principal permeable. Pulmones adecuadamente insuflados, sin imágenes de condensación ni nódulos sospechosos. Engrosamiento pleuropulmonar apical bilateral, sin cambios. No se observa derrame pleural. Corazón de tamaño normal. No se observa derrame pericárdico. Calcificaciones en arterias coronarias. Grandes vasos mediastínicos de trayecto y calibre normales. Mínima ateromatosis calcificada en la aorta descendente. No se observan linfonodos mediastínicos aumentados de tamaño. Linfonodo paracardíaco de 5 mm, sin cambios. Esqueleto torácico sin lesiones infiltrativas evidentes. Cambios degenerativos de la columna dorsal. Leve acuñamiento anterior de el cuerpo vertebral de T12. Catéter venoso subclavio izquierdo, con extremo distal en vena cava superior.

IMPRESIÓN:
Estudio sin evidencia de diseminación de su enfermedad en el tórax. Ateromatosis aortocoronaria.